Hallazgos:
Arbol tráquea y bronquios principales permeables, de calibre conservado. No se observan focos de condensación. Nódulo plano poligonal de 14 mm en la língula (imagen N° 77). pequeño foco de opacidad en árbol en brote en LSI (img 67). No se observa derrame pleural. Corazón de tamaño normal. Vasos mediastínicos de calibre y trayecto normales. No se observan linfonodos aumentados de tamaño. No se observan lesiones óseas traumáticas ni destructivas evidentes en el esqueleto óseo torácico. Reservorio de quimioterapia en región subcutánea pectoral derecha, con catéter con extremo distal en vena cava superior.

Impresión:
Nódulo pulmonar de aspecto indeterminado. Foco de bronquiolitis en LSI.